Informe de TC de tórax
Descripción de hallazgos: Árbol traqueo-bronquial principal y permeables. No se observa imágenes de condensación. Nódulo de 3 mm en língula (imagen 175). Pequeño nódulo de 2 mm en el segmento posterior del lóbulo superior derecho adosado a la cisura, con aspecto de linfonodo intrapulmonar. Finas atelectasias bilaterales. Grandes vasos mediastínicos de calibre y trayecto normales. Placas ateromatosas hipodensas aórticas y de vasos supraaórticos, algunas parcialmente calcificadas. Corazón de tamaño normal. Calcificaciones en arterias coronarias. Pericardio sin alteraciones. No se observa derrame pleural. No se identifica adenopatías mediastínicas ni axilares. Esqueleto torácico sin lesiones de aspecto infiltrativo evidente. Puente óseo entre quinta y sexta apófisis espinosas, que impronta suavemente el aspecto posterior del canal raquídeo.
Impresión diagnóstica: Pequeño nódulo pulmonar lingular de naturaleza indeterminada. Ateromatosis aortocoronaria y de vasos supraaórticos.